Tomografía computada de tórax
Hallazgos: El árbol traqueobronquial principal se encuentra permeable. No se observan linfonodos mediastínicos aumentados de tamaño. Corazón de adecuado tamaño. No se identifica derrame pericárdico. No se identifican signos de contusión pulmonar. Moderado derrame pleural izquierdo, asociada a condensación basal ipsilateral, probablemente secundario a fenómenos de atelectasia pasiva. Se observan múltiples fracturas costales, en el aspecto posterior de ambas primera costillas, y a izquierda desde la 3° hasta la 10° costilla en sus aspectos póstero-laterales, varias de ellas con doble rasgo, con carácter de tórax volante. Fractura de la apófisis transversa de T2 a derecha y de T9 y T12 a izquierda, escasamente desplazadas. Se observa un pequeño fragmento de densidad ósea de aproximadamente 4 mm ubicada en la pared torácica posterior izquierda. Fractura conminuta del cuerpo de la escápula izquierda, en su porción infraespinosa, con preservación del la glenoides.
Impresión: Múltiples fracturas costales bilaterales con carácter de tórax volante a izquierda, y en la apófisis transversas de algunos cuerpos vertebrales torácicos. Fractura conminuta de escápula izquierda. Derrame pleural a izquierda en moderada cuantía, asociada a condensación basal ipsilateral, probablemente secundario a fenómenos de atelectasia pasiva.